INFORME DE TC DE TÓRAX
HALLAZGOS: Tráquea y vía aérea central permeable, de calibre normales. Pulmones bien expandidos, sin imágenes de consolidación, ni nódulos sospechosos. No observo adenopatías mediastínicos, timo de tamaño normal para la edad del paciente. No se demostró lesiones óseas sospechosas.
IMPRESIÓN: Sin evidencias de diseminación torácica de enfermedad de base.